TC de tórax
Antecedentes clínicos de lupus y sjogren. Traquea y bronquios principales de calibre normal, permeables. Linfonodos en cisura del lóbulo medio de 4 mm. No se identifican lesiones nodulares pulmonares ni áreas de condensación. Cavidades pleurales libres. Corazón de tamaño y configuración normales. Arteria pulmonar de calibre normal. Aorta de calibre y trayecto adecuado de hasta la ateroma calcificadas en el cayado. Vena cava superior y troncos vasculares supraórticos de calibres conservados. No se identifican adenopatías mediastínicas ni axilares. Glándula tiroides y esófago sin lesiones. Planos parietales del tórax se encuentra continuos. No se identifican lesiones óseas de carácter destructivo. Hemangioma en cuerpo vertebral de T2. Se extiende hacia el pedículo derecho. Disminución difusa de coeficiente atenuación hepática con caracteres de esteatosis.
Impresión: Sin evidencia de alteración pulmonar intersticial. Leve ateromatosis aórtica. Esteatosis hepática difusa.